Informe de TC de tórax

Hallazgos:
Árbol traqueo-bronquial principal permeable. Pulmones adecuadamente insuflados, sin imágenes de condensación, con mínimas áreas de enfisema paraseptal apical, sin cambios. Opacidad nodular en vidrio esmerilado de 8 mm, en el segmento anterior del lóbulo superior derecho, sin cambios al comparar con previos. Superficies pleurales y pericardio sin alteraciones. Corazón de tamaño normal. Grandes vasos mediastínicos de trayecto y calibre normales. El tronco de la arteria pulmonar mide 23mm. Trombo en la vena innominada en el trayecto del catéter de quimioterapia, asociado a circulación colateral. No se observan linfonodos mediastínicos aumentados de tamaño. Esqueleto torácico sin lesiones. Reservorio de quimioterapia adyacente al margen anterior del músculo pectoral mayor izquierdo, sin colecciones adyacentes.

Impresión diagnóstica:
Opacidad nodular en el LSD, sin cambios al comparar con estudios previos. Trombosis peri catéter en la vena innominada. Mínimo enfisema pulmonar.